Tomografía computada de tórax
Hallazgos: Adquisición en leve espiración. Árbol traqueobronquial principal permeable. Engrosamiento difuso y moderado de las paredes bronquiales que predominan en las regiones medias y en los lóbulos inferiores. Leve enfisema paraseptal apical bilateral. Imágenes nodulares centrolobulillares y engrosamiento bronquiolar en el segmento anterior del lóbulo superior derecho.. También se observan algunas opacidades nodulares de similares características en las bases pulmonares. Parénquima pulmonar sin imágenes de condensación o nódulos sospechosos. No se observan signos sugerentes de una enfermedad intersticial. Superficies pleurales y pericardio sin alteraciones. Corazón de tamaño normal. Aorta torácica de trayecto y calibre conservado. El tronco de la arteria pulmonar mide 33 mm. No se observa linfonodos mediastínicos aumentados de tamaño. Pequeña hernia hiatal. No se aprecia lesiones óseas traumáticas ni destructivas.
Impresión diagnóstica: Moderados signos inflamatorios bronquiales. Los pequeños nódulos periféricos descritos corresponden a impactación mucosa y bronquiolitis infecciosa